Informe de TC de tórax

Hallazgos:
Se logra adecuado contraste a nivel de arteria pulmonar y ramas segmentarias. No se observa defectos de llene sugerentes de trombos. Arteria pulmonar a nivel de la bifurcación de calibre normal. Cámaras cardiacas de tamaño normal, sin desviación de septo y con relación VD/VI menor a 1. Árbol tráqueo-bronquial principal permeable. No se observa imágenes de condensación ni nódulos sospechosos. Restantes vasos mediastínicos de trayecto y calibre normal. Mínimas calcificaciones en aorta descendente. Derrame pleural laminar derecho. Atelectasias en banda en segmentos basales del lóbulo inferior derecho, lóbulo inferior izquierdo y língula. No se observa linfonodos mediastínicos aumentados de tamaño. No se observa lesiones óseas de aspecto agresivo.

Impresión:
Examen sin evidencias de tromboembolismo pulmonar. Atelectasias en banda en LID, LII y língula.